Hallazgos: Árbol tráqueo-bronquial principal permeable. En el lóbulo superior izquierdo, adyacente al hilio se observa un quiste de paredes finas de 22 mm de diámetro. Imagen aislada de enfisema en el lobulo superior izquierdo. No se observan imágenes de condensación ni nódulos. Superficies pleurales y pericardio sin alteraciones. Corazón de tamaño normal. Grandes vasos mediastínicos de calibre y trayecto normales. No se observan linfonodos mediastínicos aumentados de tamaño. Linfonodos axilares bilaterales levemente aumentados de tamaño. Esqueleto torácico sin lesiones traumáticas ni infiltrativas evidentes.
Impresión: Quiste pulmonar en el lóbulo superior izquierdo.